Descripción de hallazgos: Examen limitado por artefacto de respiración del paciente. Árbol tráqueo-bronquial principal de calibre normal y permeable. Pulmones moderadamente insuflados, sin focos de condensación. En el LSI en el segmento anterior se identifica imagen nodular, en vidrio esmerilado de 14 mm, otra de similares características se evidencia en el segmento apicoposterior que mide 7 mm. No hay derrame pleural ni neumotórax. Aorta torácica, troncos arteriales supra aorticos y arteria pulmonar de calibre normales y permeables. Corazón de tamaño normal, sin derrame pericardico. No se observa linfonodos mediastínicos mayores a 10 mm.
Impresión: Imágenes nodulares apicales izquierdas de probable origen infeccioso que, se sugiere controlar.